Antecedentes: Obs tromboembolismo pulmonar. Se compara con tomografía de 20 septiembre de 1019
Hallazgos: En el territorio vascular pulmonar no se observan defectos de llene que sugieran trombos. El tronco de la arteria pulmonar mide 28 mm. Persisten las malformaciones arteriovenosas bilaterales sin signos de complicación. Corazón de tamaño normal, sin signos sobrecarga derecha. Aorta de trayecto y calibre conservado. Leve derrame pericárdico sin variaciones. Linfonodos hiliares y mediastínicos de tamaño normal. Derrame pleural marginal izquierdo y moderado a derecha. Atelectasia pasiva en el lóbulo inferior derecho. No se observan nódulos ni focos de condensación. Estructura ósea sin lesiones destructivas o infiltrativas.
Impresión diagnóstica: Sin evidencia de tromboembolismo pulmonar. Malformaciones arteriovenosas sin variaciones. Derrame pleural bilateral mayor a derecha.